TC de tórax

Descripción de hallazgos:
Examen técnicamente adecuado, con una correcta atenuación de la arteria pulmonar y sus ramas segmentarias. No se observan defectos de llene endovasculares compatibles con trombos. El tronco de la arteria pulmonar mide 27 mm de diámetro, la raíz de la aorta mide 33 mm. Corazón de tamaño normal, con una relación VD/VI < 1. Restantes vasos mediastínicos sin alteraciones. Linfonodos mediastínicos menores de 10 mm. Superficies pleurales y pericardio sin alteraciones. Imágenes de secreciones endoluminales en tráquea distal. Presencia de enfisema paraseptal y centrolobulillar de predominio hacia los ápices. Áreas de consolidación multifocal en segmentos posterior del LSD, apicoposterior del LSI y lóbulos inferiores, asociadas a nódulos centrolobulillares mal definidos, de predominio en lóbulo inferior derecho. Nódulos pulmonares en los lóbulos superiores, el mayor a derecha con una imagen aérea en su interior de 9 mm y a izquierda el mayor de 8 mm. No se observan lesiones óseas destructivas. Sonda enteral con su extremo a nivel de estómago,

Impresión:
Examen sin signos de tromboembolismo pulmonar. Focos de condensación bilaterales compatibles con neumonia multifocal. Nódulos pulmonares bilaterales de naturaleza indeterminada.